TOMOGRAFÍA COMPUTADA DE TÓRAX
DESCRIPCIÓN DE HALLAZGOS: Vía aérea principal permeable. Bronquiectasias cilíndricas en el lóbulo medio. Engrosamiento bronquial y algunas densidades centrolobulillares periféricas en el lóbulo medio. No se observa focos de condensación. Opacidades reticulares periféricas bilaterales de predominio basal, asociadas a vidrio esmerilado y escasas bronquiolectasias por tracción, con leve respeto subpleural, que han permanecido estables respecto de examen previo. Nódulo pulmonar sólido de 13 mm en el segmento basal posterior del lóbulo inferior izquierdo, estable. Otro nódulo sólido subpleural en el segmento basal posterior del lóbulo inferior derecho de 11 mm, también sin variaciones. Algunos nódulos calcificados pulmonares bilaterales, benignos. Quiste enfisematoso en el lóbulo medio. No se observa derrame pleural. Grandes vasos mediastínicos permeables. Extensas placas de ateroma parcialmente calcificadas parietales aórticas y en troncos supraaórticos, estos últimos se encuentran elongados. Las placas de la aorta descendente presentan superficie irregular. Corazón de tamaño conservado. Calcificaciones coronarias. No se observa derrame pericárdico. No se identifica adenopatías mediastínicas, hiliares ni axilares. Glándula tiroides aumentada de volumen, de densidad heterogénea. Gran hernia diafragmática, con ascenso de fondo cuerpo gástrico y tórax, el que presenta rotación en sentido de órgano axial. Esqueleto torácico sin lesiones infiltrativas. Acentuados cambios degenerativos glenohumerales y en columna vertebral, con incurvación escoliótica de convexidad izquierda dorsolumbar.
IMPRESIÓN: Nódulos pulmonares sólidos de lóbulos inferiores, de naturaleza indeterminada, estables. Signos de enfermedad pulmonar difusa, con escasos elementos de fibrosis, también estable. Hernia diafragmática con estómago ascendido el tórax, con vólvulo órgano-axial. Ateromatosis aortocoronaria y de troncos supraaórticos.